TC DE TÓRAX

HALLAZGOS:
Examen técnicamente limitado por artefacto de movimiento respiratorio. En estas condiciones se identifica: Tubo endotraqueal con su extremo distal a 4 mm de la carina, con escasa cantidad de contenido de partes blandas en relación al trayecto del tubo y en el bronquio lobar izquierdo, sin obstruirlo. También hay contenido en el bronquio para el segmento superior y en el bronquio para el segmento basal anteromedial, del lóbulo inferior izquierdo. Pequeños quistes apicales bilaterales, de hasta 16 mm a derecha. Escaso enfisema paraseptal en lóbulo superior derecho. Atelectasia parcial del lóbulo inferior izquierdo, que compromete principalmente los segmentos basales. Condensación y atelectasia comprometiendo los segmentos lingulares del lóbulo superior izquierdo. Atelectasias subsegmentarias en lóbulo inferior derecho. No se observa derrame pleural. Corazón de tamaño normal. No se observa derrame pericárdico. Grandes vasos mediastínicos de trayecto y calibre normales, en este estudio no contrastado. Linfonodos paratraqueales superiores e inferiores bilaterales, para aórticos y sub aórticos prominentes (hasta 7 mm en su eje menor). Severa escoliosis dorso-lumbar de convexidad derecha, que determina importante deformidad de la caja torácica. Hernia hiatal conteniendo parte del fondo gástrico. Cálculo denso de 6 mm en el bacinete vesicular. Divertículos de colon sin signos de complicación.

IMPRESIÓN:
Tubo endotraqueal mal posicionado, según lo descrito. Escaso enfisema paraseptal en lóbulo superior derecho. Atelectasia parcial del lóbulo inferior izquierdo. Condensación y atelectasia comprometiendo los segmentos lingulares del lóbulo superior izquierdo. Algunos linfonodos mediastínicos prominentes. Severa escoliosis dorso-lumbar de convexidad derecha, que determina importante deformidad de la caja torácica. Hernia hiatal conteniendo parte del fondo gástrico. Colelitiasis. Divertículos de colon sin signos de complicación.